TC de tórax

Hallazgos:
Examen técnicamente adecuado, con buena opacificación de la arteria pulmonar y sus ramas. No se observan defectos de llene en el árbol arterial pulmonar compatibles con trombos. Tronco de la arteria pulmonar de 26 mm de diámetro. Cámaras cardiacas de tamaño conservado, con relación VD/VI < 1. Grandes vasos mediastínicos sin alteraciones. Ateromatosis cálcica aórtica. Persiste la adenopatía hiliar derecha de hasta 23 mm. Ha aparecido derrame pleural leve a moderado a derecha. Árbol traqueo-bronquial principal permeable. Atelectasias subsegmentarias basales derechas. Persiste el nódulo sólido en el segmento superior del lóbulo inferior derecho, actualmente impresiona medir hasta 22 mm. Nódulos de 5 mm en los segmentos superior del LII y en el segmento lateral del LM, sin cambios. Esqueleto torácico sin lesiones traumáticas ni infiltrativas evidentes. Nódulo tiroideo derecho de 27 mm, sin cambios. Incidentalmente se observan múltiples imágenes nodulares hepáticas mal definidas.

Impresión:
Examen sin evidencias de tromboembolismo pulmonar. Atelectasias subsegmentarias basales derechas. Derrame pleural derecho leve a moderado. Nódulo sólido en el lóbulo inferior derecho de aspecto neoplásico, asociado a adenopatías hiliares ipsilaterales, sin cambios significativos. Pequeños nódulos pulmonares bilaterales de naturaleza indeterminada. Nódulo tiroideo derecho. Ateromatosis aórtica. Lesiones focales hepáticas de naturaleza indeterminada.